TC DE TÓRAX
ANTECEDENTES CLÍNICOS: No consignados en orden. Tos ferina tratada en marzo de 2016.
HALLAZGOS: Árbol traqueo-bronquial principal permeable. Pulmones adecuadamente insuflados, sin imágenes de condensación. Pequeño foco de vidrio esmerilado en el lóbulo inferior izquierdo, inespecíficos. Pequeños nódulos pulmonares de hasta 5 mm (al menos 9), bien delimitados. Superficies pleurales y pericardio sin alteraciones. Corazón de tamaño normal. Grandes vasos mediastinicos de calibre y trayecto normales. No se observan linfonodos mediastinicos aumentados de tamaño. Ganglios axilares prominentes, con calcificaciones en el lado izquierdo. Esqueleto torácico sin lesiones traumáticas ni infiltrativas evidentes.
IMPRESIÓN: Pequeño foco de vidrio esmerilado en el lóbulo inferior izquierdo, inespecífico, posiblemente inflamatorio. Pequeños nódulos pulmonares de naturaleza indeterminada, con mayor probabilidad un hallazgo benigno. Se sugiere controlar